TC DE TÓRAX
ANTECEDENTES: Nódulo pulmonar derecho. Se cuenta con informe tomografías previas del año 2014 y 2016.
DESCRIPCIÓN DE HALLAZGOS: Tráquea y bronquios permeables. Dilatación bronquial cilíndrica basal bilateral y algunos bronquios dilatados en las regiones superiores. Parénquima pulmonar sin focos de condensación. En el segmento posterior del lóbulo superior derecho, adyacente a la cisura mayor persiste un nódulo con atenuación en vidrio esmerilado que según informe previo medía 9 mm en año 2014 y actualmente mide 15 mm. Su estructura es algo heterogénea sin un componente sólido definido. Se asocia a leve retracción de la cisura. La superficie pleural adyacente no presenta alteraciones. No se observan otros nódulos sospechosos. Aorta torácica y arteria pulmonar de calibre conservado. Placas de ateroma calcificadas en la pared aórtica y arterias coronarias. Corazón de tamaño normal. No se observan linfonodos hiliares o mediastínicos mayores de 10 mm. Linfonodos cervicales inferiores y axilares normales. Estructura ósea sin lesiones destructivas o infiltrativas. Signos de daño hepático crónico como hallazgo incidental.
IMPRESIÓN: Nódulo subsólido en el lóbulo superior derecho que habría aumentado de tamaño según informe de tomografía del año 2014. Se sugiere considerar evaluación histológica. Bronquiectasias cilíndricas de predominio basal. Aterosclerosis aórtica y coronaria.